Hallazgos:
Leve artefacto de movimiento cardiaco, que degrada la calidad del estudio. Adecuado contraste de arteria pulmonar y ramas principales. No se observan defectos de llene sugerentes de trombos. Tronco de la arteria pulmonar aumentado de calibre, mide 34 mm. Corazón aumentado de tamaño, especialmente con crecimiento de las aurículas, con una relación VD - VI, menor de 1. Calcificaciones en anillo valvular mitral y plano valvular aórtico. Aorta permeable y de calibre conservado, con placas de ateromas mixtas parietales aórticas y en troncos supra aórticos. Leve derrame pericárdico. Linfonodos mediastínicos normales, algunos parcialmente calcificados. No se observa derrame pleural. Vía aérea principal permeable. No se observan focos de condensación. Bronquioloectasias y bronquiectasias por tracción de predominio periférico y basal bilaterales, asociadas a leve retículo y panalización especialmente en el lóbulo inferior derecho. Pequeño nódulo pulmonar periférico en el segmento anterior del lóbulo superior derecho de 8 mm, presente en examen previo. Esqueleto torácico sin lesiones destructivas. Tenues opacidades pulmonares bilaterales en vidrio esmerilado de distribución en parche y predominio en lóbulos superiores.

Impresión:
Examen sin evidencias de trombo embolismo pulmonar. Signos de hipertensión pulmonar. Enfermedad pulmonar difusa, con elementos de fibrosis, con patrón consistente con UIP. Leve derrame pericárdico.